Informe de TC de tórax
Descripción de hallazgos: Examen técnicamente adecuado, con buena opacificación de la arteria pulmonar y sus ramas. No se observan defectos de llene en el árbol arterial pulmonar compatibles con trombos. Tronco de la arteria pulmonar de 27 mm de diámetro. Cámaras cardiacas de tamaño conservado, con relación VD/VI < 1. Leve cantidad de líquido pericárdico. Grandes vasos mediastínicos sin alteraciones. No se observan linfonodos hiliares aumentados de tamaño. Adenopatía paracardiaca de 9 mm. Superficies pleurales sin alteraciones. Vía aérea principal permeable. Nódulos pulmonares bilaterales, el mayor de ellos con atenuación en vidrio esmerilado de 7 mm en el segmento basal lateral del lóbulo inferior derecho (imagen 223). No se observa imágenes de condensación. Dos pequeñas imágenes escleróticas aisladas en cuerpos vertebrales. Conglomerado de adenopatías con centro hipodenso axilares izquierdas, de hasta 81 mm de diámetro.
Impresión: Examen sin evidencias de tromboembolismo pulmonar. Nódulos pulmonares bilaterales de aspecto indeterminado. Conglomerado de adenopatías axilares izquierdas que podrían corresponder a implante secundario.